TC de tórax
Hallazgos: Pulmones bien insuflados. Tráquea y vía aérea principal permeable. Tubo orotraqueal ubicado a 2 cm de la carina. Pulmones bien insuflados. Opacidades pulmonares bilaterales bibasales de aspecto atelectásico asociados a la presencia de moderado derrame pleural mayor a derecha. Presencia de derrame pleural intracisural. Nódulo pulmonar de 2 mm ubicado en el segmento superior de la língula. Otro nódulo pulmonar de 1 mm ubicado en el segmento anterior del lóbulo superior derecho. Grandes vasos pulmonares de aspecto normal, con aumento del calibre del tronco de la arteria pulmonar el cual mide 30 mm, sin identificarse claras imágenes endoluminales sugerentes de trombosis. Cambios degenerativos en la columna torácica. No se identifican linfonodos mediastínicos aumentados de tamaño. Ateromatosis coronaria y de aorta torácica. Arterias bronquiales de tamaño conservado.
Impresión: Focos de condensación atelectásicos bilaterales asociados a moderado derrame pleural mayor a derecha. Pequeños nódulos pulmonares bilaterales de naturaleza indeterminada. Leve aumento de calibre de la arteria pulmonar. Ateromatosis coronaria y aórtica.